HALLAZGOS:
Adecuada opacificación de tronco de arteria pulmonar y sus ramas principales. No se identifican defectos de llenado intraluminales en arterias pulmonares hasta sus ramas segmentarias. Arteria pulmonar de calibre en el limite normal máximo (29 mm). Corazón aumentado de tamaño, especialmente la aurícula izquierda. No se observa derrame pericárdico. Relación V. Derecho / V. Izquierdo menor a 1 Vasos mediastínicos de trayecto normal Tráquea y bronquios principales de calibre y trayecto normal. Septos engrosados en ambos campos pulmonares de predominio basal, además de algunas zonas de vidrio esmerilado, compatibles con edema pulmonar. No se observan linfonodos mediastínicos mayores de 10 mm.

IMPRESIÓN:
Examen negativo para tromboembolismo pulmonar. Signos de edema pulmonar